Informe de TC de tórax

Hallazgos:
Tráquea y bronquios principales permeables. Persiste un nódulo pulmonar en “vidrio esmerilado” en el segmento apical del lóbulo superior derecho de 9 mm., sin variación. No observo nódulos pulmonares sólidos. No observo derrame pleural ni neumotórax. Corazón y grandes vasos de calibre y trayecto normal. Placa ateromatosa mixta en el arco aórtico. Corazón de tamaño normal. No hay derrames pleural ni pericárdico.

Impresión diagnóstica:
Nódulo en vidrio esmerilado del lóbulo superior derecho, estable. Resto sin variación significativa.